Informe de TC de tórax
Hallazgos: Tráquea y bronquios principales permeables, con algunos fenómenos de impactación mucosa. Moderado derrame pleural bilateral. Focos de condensación que comprometen grande parte de los lóbulos inferiores con aspecto de atelectasia pasiva Nódulo pulmonar de 3 mm. en el segmento lateral del lóbulo medio. Superficies pleurales lisas. Grandes vasos mediastínicos de trayecto y calibre normales, con placas de ateroma calcificadas en la aorta y troncos supra-aorticos. No se identifica linfonodos mediastínicos aumentados de tamaño. Corazón de tamaño normal.
Impresión: Derrame pleural bilateral de moderada cuantía. Foco de consolidación de lóbulos inferiores asociado al derrame Ateromatosis cálcica aórtica. Nódulo pulmonar derecho de naturaleza indeterminada.